TOMOGRAFÍA COMPUTADA DE TÓRAX
HALLAZGOS: Árbol traqueo-bronquial principal permeable. Pequeños engrosamientos nodulares de la pared de la tráquea distal y de la carina, posiblemente secreciones. Leve dilatación bronquial cilíndrica basal izquierda. No se observa focos de condensación. Persisten signos de fibrosis pulmonar, caracterizados por panal exuberante bilateral mayor en lóbulos inferiores y a derecha, sin cambios significativos. Pequeños focos aislados de retículo intralobulillar asociado a bronquiectasias y bronquiolectasias por tracción, también sin cambios. En campo pulmonar derecho se mantiene pequeños nódulos, sin cambios respecto a estudio previo. En el aspecto posterior del segmento apical derecho se mantiene engrosamiento focal pleural localizado, sin cambios. Resto de superficies pleurales sin alteraciones. No se observa derrame. Pericardio sin alteraciones evidentes. Corazón de tamaño normal. Calcificaciones coronarias. Grandes vasos del mediastino de trayecto y calibre normales. Ateromatosis calcificada de arco aórtico, vasos supra aórticos y aorta descendente. El tronco de la arteria pulmonar mide 30 mm. Linfonodos mediastínicos, el mayor de hasta 8 mm, medido en su eje corto, sin variaciones significativas. Nódulos tiroideos, el mayor a nivel del istmo, descritos en previo. Espondilosis dorsal. Fractura por aplastamiento de la plataforma superior de T12 y leve acuñamiento de algunos cuerpos vertebrales dorsales superiores, presentes en estudio previo. Acentuados cambios degenerativos glenohumerales izquierdos. Pequeña hernia hiatal por deslizamiento. Cicatrices renales derechas.
IMPRESIÓN DIAGNÓSTICA: Enfermedad pulmonar intersticial fibrosa patrón concordante con neumonía intersticial usual (UIP), estable. Pequeños nódulos pulmonares derechos sin cambios. Enfermedad ateromatosa de la aorta. Hernia hiatal.